TC de tórax

Hallazgos:
Árbol tráqueo-bronquial principal permeable. Focos de vidrio esmerilado parcheados bilaterales, de predominio periférico. No se observan nódulos sospechosos. Atelectasias subsegmentarias en lóbulo medio y língula y segmentos basales. Superficies pleurales y pericardio sin alteraciones. No se observa derrame pleural. Corazón de tamaño normal. No se observa derrame pericárdico. Grandes vasos mediastínicos de trayecto y calibre normal. Pequeña placa ateromatosa calcificada a la arteria innominada. Adenopatía subcarinal de 10 mm. Hernia hiatal por deslizamiento, con ascenso del cardias y tejido adiposo hacia el tórax. Pequeña hernia de Bochdalek derecha, no complicada. Hígado de forma y tamaño normal, con disminución difusa de su densidad.

Impresión:
Ocupación alveolar multifocal, compatible con neumonía por COVID-19. Hernia hiatal por deslizamiento. Esteatosis hepática difusa.